TOMOGRAFÍA COMPUTADA DE TÓRAX

HALLAZGOS:
Adecuado contraste de la arteria pulmonar y sus ramas, defecto de llenado y dilatación en ramas subsegmentarias apicales del lóbulo superior derecho, compatibles con trombos. Tronco de la arteria pulmonar de calibre normal. Corazón con dilatación de la aurícula izquierda, leve derrame pericárdico. Calcificaciones en arterias coronarias. Aorta permeable, con placas de ateroma calcificadas parietales. Leve derrame pleural bilateral mayor a derecha. Adenopatías mediastínicas paratraqueales superiores e inferiores bilaterales, subaórticas, subcarinales, retrocrurales e hiliares bilaterales, mayores que en examen previo, formando conglomerados, especialmente en los hilios. Adenopatías supraclaviculares bilaterales. Tráquea permeable. Condensaciones mal definidas múltiples parcheadas bilaterales en todos los lóbulos, con mayor compromiso peribroncovascular y en los lóbulos superiores, determinando disminución del calibre bronquial, se mezclan con las adenopatías hiliares y se asocian a engrosamiento del intersticio axial y periférico bilateral nodular. Lesiones escleróticas vertebrales en la unión dorsolumbar, que no estaban presentes en examen previo. Hígado con múltiples lesiones focales hipovasculares de aspecto secundario y una lesión de aspecto quístico periférica en el lóbulo derecho. Dilatación piélica y de la porción visible del uréter a derecha y gran lesión quística renal izquierda. Conglomerado adenopático retroperitoneal. De línea reservorio en pared torácica izquierda, con extremo de catéter insinuado en la unión yugulo subclavia izquierda.

IMPRESIÓN DIAGNÓSTICA:
Tromboembolismo pulmonar subsegmentario del lóbulo superior derecho, de aspecto agudo, sin signos de sobrecarga ventricular derecha. Conglomerados adenopáticos multicompartimentales, según lo descrito. Leve derrame pleural bilateral. Condensaciones multifocales, que pueden ser de origen infeccioso o neoplásico. Signos sugerentes de linfangitis carcinomatosa y edema pulmonar sobreagregado. Ateromatosis aortocoronaria.